Informe de TC de tórax

Descripción de hallazgos:
Árbol traqueo-bronquial principal permeable. Parénquima pulmonar sin imágenes de condensación ni nódulos mayores de 4 mm. Pequeños nódulos calcificados bilaterales de hasta 3 mm, sin cambios. Corazón de tamaño normal. No se observa derrame pericárdico. Grandes vasos mediastínicos de trayecto y calibre normales. Como variante anatómica se observa el origen directo desde el cayado aórtico de la arteria vertebral izquierda. Linfonodos y mediastínicos de tamaño normal. No se observa derrame pleural. Persiste en el plano muscular de la región subescapular izquierda un pequeño remanente de tejido adiposo, en relación con lipoma operado, de 10 mm, sin cambios significativos respecto del examen previo. Esqueleto torácico sin lesiones óseas destructivas.

Impresión diagnóstica:
Examen sin cambios significativos.